TC de tórax

Hallazgos:
Tráquea y bronquios de calibre normal, permeables. No se identifican imágenes de condensación ni nódulos pulmonares sospechosos. Linfonodo subcisural de 3 mm en lóbulo superior izquierdo. Pequeños granulomas pulmonares calcificados de 2 mm izquierdos. Superficies pleurales y pericardio sin alteraciones. Grandes vasos mediastínicos de calibre normales. Como variante anatómica la arteria carótida común izquierda se origina del tronco braquiocefálico. Placa de ateroma calcificada en origen de arteria subclavia izquierda, sin estenosis significativa. No se identifican adenopatías en mediastino ni axilares. Esqueleto torácico sin lesiones de aspecto destructivo ni infiltrativo evidentes. Leve ascenso de la unión esofagogástrica, con contenido líquido y leve dilatación del esófago torácico. Linfonodo periesofágico de 3 mm, inespecífico.

Impresión:
Pequeña hernia hiatal. Leve ateromatosis cálcica en origen de la arteria subclavia izquierda.